Hallazgos: Resección del lóbulo medio. Suturas de esternotomía indemnes. Árbol tráqueo-bronquial principal permeable. Aorta ascendente de 4.3 cms. Calcificaciones parietales aórticas y coronarias. Nódulo de 3 mm en el segmento lateral del lóbulo inferior derecho. Nódulo de 5 mm mal delimitado del segmento superior del lóbulo inferior derecho Nódulos calcificados menores de 3 mm, en los segmentos apical y apicoposterior de los lóbulos superior derecho e izquierdo respectivamente, y en el segmento anteromedial del lóbulo inferior izquierdo. Derrame pleural derecho e intracisural. Linfonodos mediastinicos e hiliares de tamaño normal Corazón de tamaño normal.
Impresión: Nódulos pulmonares de características indeterminadas. Nódulos pulmonares calcificados de características benignas. Dilatación de la aorta ascendente. Derrame pleural derecho leve.